DESCRIPCIÓN DE HALLAZGOS:
Árbol traqueo-bronquial principal permeable. Pulmones adecuadamente insuflados, sin imágenes de condensación. No se observan nódulos sospechosos. Superficies pleurales y pericardio sin alteraciones. Corazón y grandes vasos mediastínicos sin alteraciones. Ateromatosis aorto-coronaria, con stent coronario. No se observan linfonodos mediastínicos aumentados de tamaño. Catéter con reservorio en pared torácica izquierda, sin cambios de posición. Resto sin variaciones.

IMPRESIÓN DIAGNÓSTICA:
Control Ca de colon, sin cambios significativos respecto a examen previo.